TOMOGRAFÍA COMPUTADA DE TÓRAX

HALLAZGOS:
Árbol traqueo-bronquial principal permeable. Extenso compromiso pulmonar bilateral tanto periférico como peribroncovascular, caracterizado por vidrio esmerilado y condensación, el vidrio esmerilado predomina en regiones anteriores y superiores y las condensaciones hacia posterior y en las bases. No se identifican nódulos sospechosos. Superficies pleurales y pericardio sin alteraciones. Corazón de tamaño normal. Ateromatosis coronaria. Grandes vasos mediastínicos de trayecto y calibre normales. Ateromatosis aórtica y de vasos supraaórticos. No se identifican linfonodos mediastínicos mayores 10 mm. Esqueleto torácico sin lesiones de aspecto agresivo. Calcificación ovalada de 22 mm de diámetro máximo espesor del tejido mamario derecho. Pequeña hernia hiatal por deslizamiento. En la porciónes visibles del abdomen se identifican dos quistes simples en el lóbulo hepático derecho.

IMPRESIÓN:
Compromiso parenquimatoso pulmonar bilateral multifocal altamente sugerente de neumopatía COVID 19. Ateromatosis aortocoronaria y de vasos supraaórticos. Nódulo calcificado mamario derecho, inespecífico. Pequeña hernia hiatal. Quistes hepáticos simples.